Informe de TC de tórax
Hallazgos: Vía aérea principal permeable. No se observa focos de condensación ni nódulos pulmonares mayores de 4 mm. Pequeño nódulo calcificado en el segmento basal anteromedial del lóbulo inferior izquierdo, benigno. Leve enfisema centrolobulillar y paraseptal bilateral. No se identifica derrame pleural. Grandes vasos del mediastino permeables y de calibre conservado. Placas de ateroma parcialmente calcificadas parietales aórticas. Corazón de tamaño normal. No se observa derrame pericárdico. Linfonodos mediastínicos de tamaño normal. No se observa adenopatías hiliares ni axilares. Esqueleto torácico sin lesiones destructivas.
Impresión diagnóstica: Leve enfisema pulmonar. Ateromatosis aórtica.